Tomografía computada de tórax

Hallazgos:
Se obtuvo adecuada opacificación de la arteria pulmonar, de sus ramas principales, derecha e izquierda, lobares y segmentarias, no evidenciando defectos endoluminales sugerentes de trombos. El diámetro de la arteria pulmonar, de grosor normal. Corazón de tamaño normal. Relación ventrículo derecho-ventrículo izquierdo, es menor a 1. No hay derrame pericárdico. Algunas linfoadenopatías hiliares bilaterales, de pequeño tamaño. No se observa linfonodos mediastínicos aumentados de tamaño. Tráquea y bronquios principales permeables. Desplazamiento de la tráquea a izquierda, secundario a masa sólida dependiente del lóbulo tiroídeo derecho, que mide 5.5cm en el eje mayor. Pulmones de volumen conservado. No se observa focos de condensacion. Al menos cuatro nodulos en la periferia de los segmentos basales del lóbulo inferior derecho, el mayor de 4mm. No hay derrame pleural, tampoco neumotórax.

Impresión diagnóstica:
Examen sin evidencias de tromboembolismo pulmonar. Pequeños nódulos basales derechos. Masa sólida dependiente del lóbulo tiroideo derecho.